Informe de TC de tórax

Hallazgos:
Árbol tráqueo bronquial principal permeable. Pulmones adecuadamente insuflados, sin focos de condensación. Nódulo sólido de 4 mm, en el segmento lateral del lóbulo medio (imagen 66). Nódulo sólido de 4 mm, en el segmento superior del lóbulo inferior derecho (imagen 58). Nódulo sólido con algunas lobulaciones, de 11 mm, en el segmento anterior del lóbulo superior izquierdo (imagen 51). Nódulo sólido, con algunas especulaciones, en el segmento apicoposterior del lóbulo superior izquierdo, de 16 mm (imagen 63). Superficies pleurales sin alteraciones. Corazón de tamaño normal. Pericardio sin alteraciones. Grandes vasos mediastínicos de trayecto y calibre conservados. No se identifica linfonodos mediastínicos aumentados de tamaño. Esqueleto torácico sin lesiones.

Impresión diagnóstica:
Nódulos pulmonares bilaterales, compatibles con implantes secundarios de primario conocido.